Tomografía computada de tórax

Descripción de hallazgos:
Vía venosa central subclavia derecha, con su extremo distal en la vena cava superior. Árbol tráqueo bronquial principal permeable. Persiste gran foco de condensación heterogéneo que compromete el LID, lóbulo medio y segmento posterior del LSD. En el presente control se han reemplazado algunas áreas en vidrio esmerilado vistas en examen previo por consolidación. Existe un leve menor compromiso del segmento posterior del LSD. Engrosamiento del intersticio periférico y peribroncovascular derecho. Ha disminuido la tenue opacidad en vidrio esmerilado del LII, persistiendo pequeñas atelectasias subsegmentarias en banda. Cambios de aspecto cicatricial con calcificaciones en ápice pulmonar izquierdo, sin cambios. Persiste el derrame pleural derecho de similar cuantía. En relación al segmento basal anterior del LID, se aprecia imagen con densidad de partes blandas, consistente con engrosamiento pleural asociado a derrame. El lóculo ubicado en la cisura menor, se mantiene de similar cuantía. Derrame laminar izquierdo, sin cambios significativos. Corazón de tamaño normal. Pericardio sin alteraciones. Grandes vasos mediastínicos de trayecto conservados. Persisten las adenopatías supraclaviculares, axilares derechas, paratraqueales superiores e inferiores bilaterales, subcarinales, hiliares y paracardíacas derechas, algunas de menor tamaño y otras de mayor tamaño que en examen previo. No se observan lesiones óseas destructivas.

Impresión:
Derrame pleural derecho complicado, con engrosamiento pleural de aspecto neoplasico. Extenso foco de condensación y compromiso intersticial pulmonar derecho, persistentes. Resto del examen sin cambios significativos.